DESCRIPCIÓN DE HALLAZGOS: Árbol tráqueo-bronquial principal permeable. Grandes vasos mediastínicos de trayecto y calibre normal. Pulmones bien insuflados, sin imágenes de condensación. Nódulo calcificado de 6 mm en segmento basal anterior del lóbulo inferior derecho. Pequeños nódulos pulmonares periféricos menores de 5 mm en ambos lóbulos superiores. Densidades irregulares perifericas de aspecto residual en ambos lóbulos superiores. No se observa derrame pleural. Linfonodo cervical inferior izquierdo y mediastínicos paratraqueales inferiores con diámetro mayor a 10 mm en el eje corto, algunos de ellos calcificados. Corazón de tamaño normal. Catéter subclavio derecho con lumen distal en vena cava superior.
IMPRESIÓN DIAGNÓSTICA: Examen sin evidencias de compromiso infeccioso del parenquima pulmonar. Adenopatias cervicales y mediastinicas. Pequeños nódulos sólidos en ambos lóbulos superiores de naturaleza indeterminada. Catéter bien posicionado.